Hallazgos:
Extenso derrame pleural bilateral discretamente mayor a izquierda. En el espesor del derrame pleural derecho se observa extensas áreas hiperdensas que pueden corresponder a coágulos. Drenaje pleural derecho con su extremo distal en tercio medio y posterior. Condensación global de los lóbulos inferiores posiblemente de atelectasia pasiva secundaria al derrame. También se observa condensación periférica del parénquima pulmonar de los lóbulos superiores adyacente al derrame pleural. El árbol traqueobronquial principal se observa permeable. Las estructuras vasculares del mediastino se observan de trayecto y calibre normal. No se observa linfonodos mediastínicos aumentados de tamaño. Cámaras cardiacas de tamaño dentro de rangos normales. Derrame pericárdico de leve a moderada cuantía. Abundante líquido ascítico.